Antecedentes clínicos:
Síndrome psicótico en estudio, sospecha de encefalitis autoinmune. Búsqueda de neoplasia oculta.

Descripción de hallazgos:
Artefacto por movimiento respiratorio y adquisición en espiración, que degrada la calidad de imagen. Vía aérea principal permeable. No se observa focos de condensación ni nódulos pulmonares sospechosos. Atelectasias bibasales. No se observa derrame pleural. Grandes vasos mediastínicos permeables. Dilatación de la aorta descendente proximal, mide 37 mm. Corazón de tamaño conservado, no se observa derrame pericárdico. Calcificaciones en arterias coronarias. No se identifica adenopatías mediastínicas, hiliares ni axilares. Catéter por trayecto subcutáneo en hemitórax derecho. Esqueleto torácico sin lesiones infiltrativas.

Impresión:
Ateromatosis coronaria. Dilatación de aorta descendente proximal.